Descripción de hallazgos: Tráquea y bronquios principales permeables. Bronquiectasias cilíndricas aisladas en lóbulos inferiores. No se observan signos de enfermedad intersticial. Tenue patrón de atenuación en mosaico que se hace más evidente en cortes en espiración. No se observan nódulos pulmonares sospechosos. Grandes vasos mediastínicos de trayecto y calibre normal No se observa linfonodos mediastínicos aumentada tamaño. No se observa derrame pleural. Pericardio fino. Diminución difusa de los coeficientes de atenuación del hígado.
Impresión: Escasas bronquiectasias cilíndricas. Tenue patrón de atenuación en mosaico en ambos pulmones lo que puede traducir enfermedad la vía aérea pequeña. Esteatosis hepática.